HALLAZGOS:
Árbol traqueo-bronquial principal permeable. Secreciones en bronquios fuentes. Impactaciones mucosas en bronquios segmentarios del LID y subsegmentarios del lóbulo superior derecho y medio. Leve cantidad de imágenes quísticas paraseptales de aspecto enfisematoso, más abundante en los segmentos superiores de ambos lóbulos inferiores. No se observa imágenes de condensación ni nódulos sospechosos. Superficies pleurales y pericardio sin alteraciones. Corazón de tamaño normal. Grandes vasos mediastínicos de trayecto y calibre normales. No se observan linfonodos mediastínicos aumentados de tamaño. Esófago-yeyuno anastomosis amplia, ascendida al tórax. Esqueleto torácico sin lesiones infiltrativas evidentes.

IMPRESIÓN DIAGNÓSTICA:
Examen sin evidencia de diseminación intratorácica del primerio conocido. Secreciones en la vía aérea principal e impactaciones mucosas. Leve enfisema pulmonar.